Hallazgos: Se logra buen contraste de arteria pulmonar, no observándose defectos de llene en las arterias pulmonares y sus ramas principales. Árbol tráqueo-bronquial principal permeable. Grandes vasos mediastínicos de trayecto y calibre normal. Pulmones bien insuflados. Múltiples imágenes en vidrio esmerilado de distribución periférico y engrosamiento del intersticio peribroncovascular y periférico compatible con congestión pulmonar. Derrame pleural bilateral de mediana cuantía. No se observa linfonodos mediastínicos aumentados de tamaño. Corazón de tamaño aumentado de tamaño. Se identifica stents coronarios en la descendente anterior . Área de hipo perfusión miocárdica subendocardica en ventrículo izquierdo y pared septal.
Impresión diagnóstica: Examen negativo para TEP. Signos de congestión pulmonar. Cardiomegalia. Derrame pleural bilateral de moderada cuantía asociada